Informe de TC de tórax
Hallazgos: Tráquea y bronquios principales permeables. Pulmones poco insuflados con atelectasia pasiva compresiva de ambos lóbulos inferiores. Moderado derrame pleural bilateral, sin realce de las hojas pleurales ni evidencias de loculación. Ganglios mediastínicos de menos de 10 mm en la región paratraqueal y subcarinal, algunos de estos últimos calcificados. Sonda enteral por esófago torácico con extremo distal dirigido hacia el abdomen. Vía venosa central yugular derecha con extremo distal insinuado en la aurícula derecha. Corazón y grandes vasos del mediastino de calibre trayecto normales. Fracturas costales consolidadas a derecha. Mínimo enfisema pulmonar.
Impresión diagnóstica: Derrame pleural bilateral, atelectasia pasiva de lóbulos inferiores.